Informe de TC de tórax

Hallazgos:
Examen técnicamente adecuado. Se observan múltiples defectos de llene centrales que comprometen la arteria del lóbulo superior derecho y sus ramas segmentarias, la arteria para el LM, y las segmentarias basales derechas. A izquierda está comprometida la arteria del lóbulo inferior. El tronco de la arteria pulmonar es de calibre normal, mide 21 mm. Silueta cardiaca de tamaño normal, con índice VD/VI menor a 1. Discretas placas de ateroma calcificado en el cayado aórtico. Vía aérea principal permeable, con secreciones en la carina y en el bronquio fuente derecho. Escaso enfisema centrolobulillar de predominio en LS. No se observan focos de condensación. Bandas atelectásicas bibasales. Opacidades en vidrio esmerilado basales probablemente dadas por hipoventilación. No se observa derrame pleural. No se observa linfonodos mediastínicos aumentados de tamaño. Cambios degenerativos de columna dorsal.

Impresión diagnóstica:
Tromboembolismo pulmonar bilateral de ramas lobares y segmentarias, de aspecto reciente, sin signos de sobrecarga de cavidades derechas. Leve enfisema centrolobulillar de LS. Atelectasias basales.